INFORME DE TC DE TÓRAX
HALLAZGOS: Se obtiene adecuado contraste de la arteria pulmonar y sus ramas, sin identificarse defectos de llene, ni tampoco en sus ramas segmentarias y subsegmentarias. El tronco pulmonar presenta un diámetro de 25 mm. Existe una adecuada relación ventrículo derecho con ventrículo izquierdo y el corazón presenta un tamaño conservado No se observan nódulos pulmonares ni áreas de condensación. En el segmento superior del lóbulo inferior izquierdo, se observa una fina banda parenquimatosa periférica, de aspecto cicatricial, asociada a calcificaciones y escaso enfisema paracicatricial. Como hallazgo incidental, se observa una lesión hepática hipodensa ubicada en el segmento VIII de 2.7 cm, con algunas calcificaciones adyacentes.
IMPRESIÓN DIAGNÓSTICA: Examen negativo para TEP. Como hallazgo incidental se observa una lesión focal hepática, que de estimarse clínicamente necesario se sugiere estudiar dirigidamente.